Tomografía computada de tórax
Hallazgos: Árbol tráqueo-bronquial principal permeable. Pulmones bien insuflados, sin imágenes de condensación. Nódulo pulmonar sólido de 6 mm en segmento superior del lóbulo inferior derecho, sin cambios significativos de tamaño respecto a examen previo. Nódulos calcificados pulmonares derechos, benignos. No se observa derrame pleural. Grandes vasos mediastínicos de trayecto y calibre normales. No se observa linfonodos mediastínicos aumentados de tamaño. Corazón de tamaño normal.
Impresión diagnóstica: Nódulo pulmonar derecho de naturaleza indeterminada estable en tamaño.